Tomografía computada de tórax

Hallazgos:
Vía aérea principal permeable. Pequeño foco de condensación periférico en el segmento lateral del lóbulo medio. Leve engrosamiento septal liso en los lóbulos inferiores. No se identifica nódulos pulmonares sospechosos. No se observa derrame pleural. Leve aumento de calibre del tronco arteria pulmonar hasta 31 mm. Aumento de calibre de la aorta ascendente, mide 40 mm. No se observa placas ateromatosas calcificadas en la aorta ni en las arterias subclavias. Corazón aumentado de tamaño, a expensas de gran dilatación de las aurículas, especialmente de la aurícula izquierda. No se observa derrame pericárdico. Extensas calcificaciones en el plano valvular aórtico, con un score de calcio valvular de 4862,6 UA. Linfonodos mediastínicos de hasta 10 mm. Esqueleto torácico sin lesiones infiltrativas.

Impresión:
Cardiomegalia severa, con gran dilatación de aurícula izquierda. Signos de valvulopatía aórtica. Pequeño foco de relleno alveolar del lóbulo medio, que puede ser de origen inflamatorio - infeccioso. Algunos signos de edema pulmonar. Dilatación de aorta ascendente y del tronco de la arteria pulmonar.